TC de tórax

Hallazgos:
Traquea y bronquios permeables, de calibre normal. Pequeños nódulos pulmonares menores de 3 mm., sin cambios al comparar con estudio anterior. No se observan otros nódulos. No se observan focos de condensación. Grandes vasos de trayecto y calibre normal. Corazón de tamaño normal. Pericardio sin alteraciones. Linfonodos hiliares y mediastínicos de tamaño normal.

Impresión:
Pequeños nódulos pulmonares sin cambios al comparar con estudio anterior.